Tomografía computada de tórax
Descripción de hallazgos: Tubo traqueal con extremo a 12 mm de la carina. Tráquea y bronquios permeables. Opacidades de relleno alveolar bilateral difuso de distribución preferentemente central y mayor en el lado derecho. Derrame pleural bilateral moderado Discreto neumotórax derecho. Grandes vasos de configuración y calibre conservado. Corazón de tamaño normal. Pericardio sin alteraciones. Linfonodos mediastínicos normales. Barras de fijación de columna dorsal con tornillos transpediculares.
Impresión: Derrame pleural bilateral. Discreto neumotórax derecho. Los focos de relleno alveolar bilateral pueden corresponder a hemorragia o edema alveolar.